Hallazgos: Control mediastinitis operada, absceso cervical operado. Se compara con tomografía del 4 de julio. Hallazgos. Vía aérea principal permeable, con secreciones en el lumen de la tráquea y bronquio fuente izquierdo. No se observa focos de condensación. Engrosamiento septal liso en el pulmón derecho, mayor hacia las bases, sin variaciones significativas. Persiste derrame pleural derecho moderado con engrosamiento liso y realce de la pleura, con escasas burbujas de gas en su espesor, sin variaciones significativas. El tubo pleural derecho sin cambios de posición, en la región apical posterior del espacio pleural. No se observa neumotórax. No se observa derrame pleural a izquierda. Leve derrame pericárdico, con realce del pericardio, sin cambios. La colección líquida con burbujas de gas paracardíaca derecha ha disminuido discretamente de tamaño, su mayor espesor de 14 mm (versus 18 mm en el examen previo). Tubo de drenaje mediastínico a través de esta colección, impronta y disminuye el calibre de la vena braquiocefálica izquierda. Otro fino tubo de drenaje en el mediastino prevascular, sin cambios. Corazón y vasos del mediastino sin variaciones. Linfonodos mediastínicos de hasta 10 mm. Aumento de volumen con contenido líquido en las partes blandas cervicales anteriores, la colección paratraqueal izquierda superior y pretiroidea con algunas burbujas de gas ha disminuido significativamente de tamaño, actualmente mide aproximadamente 14 x 14 mm en el plano axial versus 35 x 29 mm en examen previo y el bolsillo pretiroideo actualmente es laminar. Se instalado un drenaje fenestrado cervical inferior. Catéter central derecho con extremo en vena cava superior. Sin lesiones óseas de carácter agresivo. Resolución casi completa del enfisema partes blandas de la pared torácica derecha.